TC de tórax

Hallazgos:
Tráquea y bronquios principales permeables. No se identifican imágenes de condensación en el parénquima pulmonar. Nódulo sólido de 6 mm, de contornos lobulados, no calcificado, en el segmento basal posterior del lóbulo inferior izquierdo, de carácter indeterminado. Banda atelectásica en el lóbulo superior izquierdo. Grandes vasos mediastínicos de calibre y trayecto conservado. El tronco de la arteria pulmonar mide 23 mm, la aorta ascendente mide 26 mm y la aorta descendente 20 mm, de diámetro mayor respectivamente. Placas de ateroma calcificadas en cayado aórtico. No se observan linfonodos mediastínicos mayores a 7 mm de diámetro menor. Imagen con densidad cálcica de 12 x 11 mm en la ventana aortopulmonar, que corresponde a linfonodos calcificados. Corazón de tamaño normal. Pericardio sin alteraciones. No se observa derrame pleural ni neumotórax. Dilatación de la vía biliar intra y extrahepática sin un factor obstructivo evidente en esta adquisición, mide hasta 12 mm a nivel del conducto colédoco. En el tercio medio del cuerpo del páncreas se identifica masa heterogénea, lobulada, que mide 49 x 30 x 44 mm en sus diámetros transverso, anteroposterior y longitudinal respectivamente con algunas áreas hipodensas en su espesor, de aspecto neoplásico. Adenopatías abdominales peripancreaticas, retroperitoneales y en el ligamento gastrohepático. Imagen redondeada adyacente al aspecto ántero-lateral del bazo, de similar realce a éste, de 5 mm, que impresiona corresponder a un bazo accesorio. Esqueleto torácico sin lesiones óseas destructivas evidentes. Tiroides de tamaño normal, con nódulos bilaterales hipodensos, de hasta 6 mm.

Impresión:
Nódulo pulmonar de carácter indeterminado en el segmento basal posterior del lóbulo inferior izquierdo. Ateromatosis cálcica aórtica. Nódulos tiroideos bilaterales. Dilatación de la vía biliar intra y extrahepática sin un factor obstructivo demostrable por este estudio. Masa de aspecto neoplásico en el tercio medio del páncreas Adenopatías abdominales.